INFORME DE TC DE TÓRAX

DESCRIPCIÓN DE HALLAZGOS:
Árbol tráqueo-bronquial principal permeable. Nódulos subpleurales con aspecto de linfonodos, permanecen estables, no se observan nuevos nódulos. No se observa focos de condensación. Superficies pleurales y pericardio sin alteraciones. Corazón de tamaño normal. Grandes vasos mediastínicos de calibre y trayecto habituales. No se observa linfonodos hiliares ni mediastínicos mayores a 10 mm. Esqueleto torácico sin lesiones destructivas. Tiroides de características habituales.

IMPRESIÓN:
Nódulos pulmonares de aspecto benigno, estables.